Tomografía computada de tórax

Hallazgos:
Examen técnicamente adecuado, con buena opacificación de la arteria pulmonar y sus ramas. Defecto de llene endoluminal en rama subsegmentaria apical para el lóbulo superior derecho. Tronco de la arteria pulmonar de 30 mm de diámetro. Cámaras cardiacas de tamaño conservado, con relación VD/VI < 1. Grandes vasos mediastínicos sin alteraciones. No se observan linfonodos mediastínicos aumentados de tamaño. No se observa derrame pleural ni mediastínico. Árbol traqueo-bronquial principal permeable. Pulmones hipoinsuflados, con múltiples bandas atelectásicas subsegmentarias en ambas bases pulmonares y apicales bilaterales. Pulmones adecuadamente insuflados. Tres nódulos calcificado de 2 mm paracisural mayor derecho (imagen 59 y 66) Esqueleto torácico sin lesiones. Adenopatías axilares bilaterales de hasta 13 mm en el eje corto.

Impresión:
Tromboembolismo pulmonar de rama subsegmentaria apical del lóbulo superior derecho. Sin signos de sobrecarga ventricular derecha. Dilatación de la arteria pulmonar. Adenopatías axilares bilaterales, inespecíficas.